Hallazgos:
Artefacto de movimiento. Vía aérea principal permeable. Pulmones hipoinsuflados No se observan imágenes de condensación. Persisten nódulos pulmonares de hasta 7 mm en el lóbulo superior izquierdo, parcialmente calcificados, de aspecto granulomatoso, sin cambios. Nódulo poligonal de 3 mm en el segmento anterior del lóbulo superior derecho, que pudiera corresponder a un linfonodo intrapulmonar. No se observa derrame pleural ni neumotórax. Grandes vasos mediastínicos de calibre normal, con algunas placas de ateroma parcialmente calcificado parietales aórticas. Como variante, la arteria vertebral izquierda se origina en el arco aórtico. Corazón de tamaño conservado. No se observa derrame pericárdico. Linfonodos mediastínicos de tamaño y morfología normales. Hernia hiatal por deslizamiento. Reservorio de quimioterapia en pared torácica anterior izquierda, con catéter con extremo en vena cava superior.

Impresión diagnóstica:
Examen sin variaciones respecto a examen previo.